Informe de TC de tórax
Descripción de hallazgos: Árbol traqueo-bronquial principal permeable. Pulmones adecuadamente insuflados. No se observa imágenes de condensación. Nódulos paracisurales poligonales y triangulares bilaterales compatibles con linfonodos intraperenquimatosos de aspecto benigno; el más grande mide 6 mm (imagen 122). No se observa nódulos sospechosos. Superficies pleurales y pericardio sin alteraciones. Corazón de tamaño normal. Grandes vasos mediastínicos calibre normal. Arteria subclavia derecha aberrante, como variante anatómica. No se observa linfonodos mediastínicos aumentados de tamaño. Esqueleto torácico sin lesiones.
Impresión: Examen sin hallazgos de significado patológico.